Descripción de hallazgos: Vía aérea principal permeable. Pequeña bronquiectasia aislada en el segmento superior del lóbulo inferior derecho. Se ha resuelto casi completamente el foco condensación del lóbulo medio, persistiendo en su lugar sólo algunas atelectasias subsegmentarias. No han aparecido nuevos focos de condensación. No se observa nódulos pulmonares sospechosos ni derrame pleural. Grandes vasos mediastínicos de calibre conservado. Calcificaciones parietales aórticas y en troncos supraaórticos. Corazón de tamaño normal. Calcificaciones coronarias. Linfonodos mediastínicos de tamaño normal. No se observa adenopatías hiliares. Esqueleto torácico sin lesiones destructivas. Nódulo hipodenso renal izquierdo, posiblemente quiste. Disminución difusa de la densidad hepática, compatible con esteatosis.
Impresión: Resolución de foco condensación del lóbulo medio. Ateromatosis aortocoronaria y de troncos supraaórticos.